Hallazgos: Árbol traqueo bronquial principal permeable. No se observa focos de condensación. Nódulo de 4 mm en el segmento lingular (imagen 72). Nódulo de 3 mm en el segmento superior del lóbulo inferior derecho (imagen 75). Grandes vasos mediastínicos permeables y de calibre conservado. Corazón de tamaño normal. Linfonodos mediastínicos de tamaño normal. No se observa derrame pleural. Reservorio subcutáneo pectoral derecho con catéter con extremo distal en vena cava superior. Esqueleto torácico sin lesiones destructivas evidentes.
Impresión diagnóstica: Pequeños nódulos pulmonares bilaterales de naturaleza indeterminada, sin cambios significativos.